Hallazgos: Tráquea y bronquios principales permeables, con retracción de los bronquios para ambos lóbulos superiores y lóbulo medio. Aumento de densidad (30 UH) de los tejidos blandos perihilares derechos, opacidad parenquimatosa perihiliar en banda en ambos lóbulos superiores, de aspecto cicatricial , lo que no ha variado significativamente, posiblemente corresponda a cambios post radioterapia. Múltiples nódulos pulmonares en campo derecho: En el plano de la cisura un nódulo de 11 mm (imagen 124) Nódulo de 9 mm en lóbulo medio (imagen 141) . Nódulo de 11 mm lóbulo medio (imagen 166). Los nódulos descritos al igual que otros nódulos de menor tamaño en el lóbulo medio permanecen de similar tamaño, y no se ha hecho evidente nuevos nódulos. Pequeñas opacidades nodulares agrupadas en el segmento basal medial del lóbulo inferior derecho, de aspecto indeterminado. Pericardio con leve derrame. No se observa derrame pleural. Corazón de tamaño normal. Calcificaciones en vasos coronarios. Grandes vasos mediastínicos de calibre y trayecto conservado. Pequeñas placas ateromatosas de la arteria subclavia izquierda.. No se observan linfonodos mediastínicos aumentados de tamaño. Marcada disminución de densidad de algunos cuerpos vertebrales dorsales, con presencia de algunas pequeñas lesiones osteolíticas. Lesión hepática subcapsular, hiperdensa en fase arterial, de 10 mm en el segmento hepático IV B , la que no ha variado. Además se observa una pequeña lesión hipodensa de 12 mm en el lóbulo hepático derecho, que puede corresponder a un quiste. Tiroides no visualizada.
Impresión: Nódulos pulmonares derechos, que permanecen estables. Pequeñas densidades nodulares en segmento basal medial del lóbulo inferior derecho, de naturaleza indeterminada, pudiendo corresponder a un foco de bronquiolitis. Bandas retractiles del parénquima pulmonar paramediastínico en lóbulos superiores, posiblemente secundaria a radioterapia. Lesión hepática sin cambios. Ateromatosis de vasos coronarios y de arteria subclavia izquierda.